TC de tórax

Hallazgos:
Extenso derrame pleural izquierdo loculado. Focos de condensación perifericos en segmentos basales del lóbulo inferior izquierdo, posiblemente por atelectasia pasiva secundaria al derrame, salvo una zona central de la condensación, de aspecto nodular e hipodensa, de aproximadamente 3 cm de diámetro, la que se sugiere controlar posterior a la resolución del derrame. Se observa realce y engrosamiento de las hojas pleurales a izquierda. Pulmón derecho sin alteraciones. Arbol traqueo bronquial principal permeable. No se observa linfonodos mediastínicos aumentados de tamaño. Cámaras cardíacas de tamaño normal.

Impresión:
Derrame pleural izquierdo loculado, posiblemente empiema. Imagen nodular hipodensa en el nucleo del lobulo inferior izquierdo, cuya naturaleza no es posible precisar. Se sugiere controlar.